Hallazgos: Nódulo de 4 mm de diámetro en el segmento basal ántero-medial del lóbulo inferior izquierdo. Nódulo de 3,4 mm en el segmento basal posterior del lóbulo inferior izquierdo de 3,4 mm. Nódulo de 6 mm de diámetro en el segmento lateral del lóbulo medio. El árbol traqueobronquial principal se observa permeable. Las estructuras vasculares mediastínicas no presentan alteraciones. No se observan linfonodos mediastínicos aumentados de tamaño. Cámaras cardiacas de tamaño normal.
Impresión: Pequeños nódulos pulmonares de naturaleza indeterminada en los segmentos mencionados.